INFORME DE TC DE TÓRAX

HALLAZGOS:
Examen limitado por artefacto de movimiento que degrada la calidad de la imagen. Se obtiene buena opacificación de la arteria pulmonar y sus ramas. No se observan defectos de llene endovasculares en el arbol arterial pulmonar sugerentes de trombos. Tronco de la arteria pulmonar de 31 mm. Relación VD / VI menor a 1. Ambos valores en rango normal. Grandes vasos mediastínicos de trayecto y calibre normales. Catéter venoso central yugular derecho con su extremo en vena cava superior. Corazón levemente aumentado de tamaño. No se observa linfonodos mediastínicos aumentados de tamaño. Imagen aérea paratraqueal superior derecha de 17 mm, con apecto de un traqueocele. Arbol traqueo-bronquial principal permeable. Pulmones hipoinsuflados Moderado derrame pleural a derecha y leve a izquierda. Ambos de leve mayor cuantía que en examen previo. Atelectasia del LID, atelectasia parcial del LII. Se observa reexpansión de la atelectasia del lóbulo medio. Leve engrosamiento septal y peribroncovascular, similar a examen previo. Esqueleto torácico sin alteraciones significativas. Edema periportal. Esplenomegalia. Líquido libre peritoneal.

IMPRESIÓN:
Examen sin evidencias de tromboembolismo pulmonar. Moderado derrame pleural a derecha y leve a izquierda. Ambos de leve mayor cuantía que en examen previo. Atelectasia del LID y atelectasia parcial del LII. Imagen aérea paratraqueal superior derecha, con aspecto de un traqueocele.